Informe de TC de tórax

Hallazgos:
Tráquea y bronquios fuentes permeables, de calibre normal. Banda atelectásica en el segmento apical y posterior del lóbulo superior derecho asociada a bronquiectasias cilíndricas, de aspecto cicatricial, sin cambios. Material de sutura y cambios postquirúrgicos en lóbulo inferior derecho. No se identifican nódulos. No se observa derrame pleural, foco de condensación ni neumotórax. Corazón de tamaño normal. Sin derrame pericárdico. Aorta de trayecto calibre normal. Tronco arteria pulmonar mide 27 mm. No se observan linfonodos mediastínicos mayores 10 mm. Linfonodo calcificado paraesofágico derecho. Linfonodo hiliar derecho de menor tamaño, actualmente mide 5 mm. Esqueleto torácico sin lesiones destructivas.

Impresión:
Banda atelectásica de aspecto cicatricial del lóbulo superior derecho, sin cambios.